Descripción de hallazgos: Árbol traqueo bronquial principal permeable. Discreta dilatación de la aorta ascendente. Placas ateromatosas calcificadas aisladas en el arco aórtico. Nódulo calcificado de 10 mm de diámetro en el segmento basal anterior del lóbulo inferior derecho, asociado a un grupo de ganglios calcificados hiliares ipsi laterales. No se observa ganglios mediastinicos aumentados de tamaño. Cámaras cardíacas de tamaño normal.
Impresión diagnóstica: El granuloma pulmonar derecho calcificado y los ganglios hiliares calcificados ipsi laterales son compatibles con secuelas de una primo infección tuberculosa. Ateromatosis cálcica aórtica.